TC de tórax

Hallazgos:
Se logra adecuado contraste a anivel de la Aorta. Se observa de adecuado calibre, con placas de ateroma, calcificados a nivel del arco y aorta descendente. No se distinguen imágenes de disección, hematoma mural ni ulcera. En sus distintos niveles mide: Nivel valvular: 21 mm. Nivel Sinusal: 28 mm. Nivel Sinotubular: 25 mm. Aorta ascendente diámetro maximo: 38 mm. Se logra adecuado contraste a nivel de arteria pulmonar y ramas segmentarias. No se observan defectos de llene sugerentes de trombos. Arteria pulmonar a nivel de la bifurcación de calibre normal. Cámaras cardiacas de tamaño normal, sin desviación de septo y con relación VD/VI menor a 1. A nivel de columna dorsal se observan fracturas por mecanismo de flexocompresión en cuerpos vertebrales T6 y T8. No se observan fracturas costales. Árbol tráqueo-bronquial principal permeable. Pulmones poco insuflados, se observan opacidades en vidrio esmerilado y reticulado intralobulillar hacia posterior de ambos pulmones mayor a derecha, de distribución periférica, sugerente de hipoventilacion. Disminución de volumen de ambos lóbulos inferiores. No se observa derrame pleural ni pericardico. No se observa linfonodos mediastínicos aumentados de tamaño. Esófago levemente dilatado, pequeña hernia hiatal.

Impresión:
Fractura cuerpo vertebral T6 y T8 No hay evidencia de síndrome aortico agudo ni tromboembolismo pulmonar. Ateromatosis calcica de la aorta.